Hallazgos: En el territorio vascular pulmonar no se observan defectos de llene que sugieran tromboembolismo. El tronco de la arteria pulmonar mide 23 mm. Corazón de tamaño normal. Aorta torácica de trayecto y calibre conservado. No se observan linfonodos hiliares o mediastínicos aumentados de tamaño. Tráquea y bronquios permeables. Cambios cicatriciales en el lóbulo superior izquierdo, con retracción y bronquiectasias. Focos de panalización pulmonar basal bilateral, mayor a izquierda. Aumento de atenuación en vidrio esmerilado de distribución difusa, levemente más destacado en las regiones peribroncovasculares. No se observan focos de condensación o nódulos. Superficies pleurales normales. No se identifican lesiones óseas. Hernia de Bochdalek en la base izquierda, con contenido adiposo, como hallazgo incidental.
Impresión: Examen sin hallazgos sugerentes de tromboembolismo pulmonar. Cambios cicatriciales en el lóbulo superior izquierdo. Fibrosis basal bilateral mayor a izquierda. Aumento de atenuación en vidrio esmerilado bilateral, que plantea el diagnóstico de toxicidad a Metotrexato. En el diagnóstico diferencial podría mencionarse un compromiso infeccioso viral o por pneumocistis. Compromiso secundario a su artritis es poco probable dado el patrón de distribución de las alteraciones.